HALLAZGOS: Cambios postquirúrgicos de cirugía de revascularización reciente, con material espumoso de hemostasia en mediastino anterosuperior, sin evidencia de hematoma a este nivel, drenajes subxifoideos, leve derrame pericárdico, y derrame pleural bilateral de escasa cuantía. No se demostró evidencia de hemorragia activa durante el estudio. Aorta torácica de calibre normal, sin placas ateromatosas significativas, troncos supraaórticos permeables. Arteria pulmonar y principales ramas permeables, sin evidencia de tromboembolismo. Tráquea y grandes bronquios permeables, pulmones poco insuflados, atelectasia pasiva compresiva parcial de los lóbulos inferiores. El segmento visible de los vasos del cuello muestra ambas arterias carótidas comunes internas, externas y arterias vertebrales permeables hasta la base del cráneo. Enfisema leve de las partes blandas profundas del cuello, y en el mediastino. Arteria coronaria parcialmente evaluadas en este estudio, puente mamario interno izquierdo permeable, visualizándose anastomosis permeable a la arteria DA, la cual no es valorable debido a su pequeño tamaño en el segmento distal. Arteria CD permeable, rama circunfleja no evaluable. Arteria DA ocluida.
IMPRESIÓN DIAGNÓSTICA: Cirugía reciente de revascularización miocárdica, puente mamario interno izquierdo permeable. Leve derrame pericárdico y derrame pleural bilateral. No se demostró evidencia de sangrado activo ni hematoma mediastínico.